HALLAZGOS: Tráquea y bronquios principales permeables. Pulmones adecuadamente insuflados. No se observan focos de condensación. Nódulos pulmonares menores de 4 mm, cisurales o alargados, de similar tamaño y aspecto en relación al estudio previo del 25 de Mayo del 2015. No se observan nuevos nódulos. Pleuras y pericardio impresionan normales. Corazón de tamaño normal. Grandes vasos mediastínicos de calibre y trayecto conservado. Linfonodo retrocrural mide 6 mm en su eje transverso, sin cambios significativos en relación al estudio previo. Resto de linfonodos mediastínicos e hiliares impresionan normales. Esqueleto torácico sin lesiones infiltrativas ni traumáticas evidentes.
IMPRESIÓN: Nódulos pulmonares de aspecto benigno, estables. Linfonodo retrocrural sin cambios respecto a estudio previo.